Hallazgos:
Tráquea y bronquios permeables. Tubo traqueal bien situado. Extensa condensación en el lóbulo superior derecho con aumento de atenuación en vidrio esmerilado periférico y broncograma aéreo, que se observaba también en radiografías previas. En este control se ha agregado extensa condensación en el lóbulo inferior derecho que compromete prácticamente todos los segmentos, con broncograma aéreo, sin evidencia de necrosis. También se observan focos de aumento de atenuación en vidrio esmerilado de distribución peribronquial numerosos, en el lóbulo superior e inferior izquierdo y condensación posterior izquierda. Leve derrame pleural bilateral. No se observa engrosamiento pleural significativo con uso de contraste endovenoso. Grandes vasos del mediastino de calibre y trayecto normal. Arterioesclerosis aórtica y coronaria. Corazón de tamaño normal. No se observan trombos intracavitarios. Linfonodos mediastínicos aumentados de tamaño, el mayor de ellos subcarinal, con mayor probabilidad reactivos. No se identifican lesiones óseas.

Impresión diagnóstica:
Extenso compromiso infeccioso multifocal mayor a derecha. No se observan signos de necrosis pulmonar en este control. Leve derrame pleural bilateral.